TC de tórax

Hallazgos:
Árbol traqueo bronquial principal permeable. Pulmones adecuadamente insuflados. Han aparecido extensas opacidades confluentes en vidrio esmerilado y algunas de aspecto nodular, en ambos lóbulos inferiores, mayor a derecha, con área de respeto subpleural. Pequeño foco de vidrio esmerilado en el segmento anterior de lóbulo superior derecho, en región subpleural. No se observan focos de condensación. No se observan nódulos sólidos sospechosos. Superficies pleurales y pericardio sin alteraciones. Grandes vasos mediastínicos de calibre y trayecto conservados. Reservorio de quimioterapia en tejido subcutáneo del hemitórax izquierdo, en región antero superior, con catéter venoso central subclavio con extremo distal en vena cava superior. Corazón de tamaño conservado. Linfonodos mediastínicos de tamaño conservado. Esqueleto torácico sin lesiones.

Impresión diagnóstica:
Examen sin evidencias de compromiso intratoráxico de su patología de base. Extenso compromiso en vidrio esmerilado de ambos lóbulos inferiores que puede estar en contexto de toxicidad a drogas. Se sugiere controlar.